Tomografía computada de tórax
Hallazgos: Tubo traqueal bien posicionado. Tráquea y ambos bronquios principales permeables. En el parénquima pulmonar persiste un patrón difuso de relleno alveolar multifocal bilateral, que no ha variado en forma significativa con respecto al control precedente. Persiste también derrame pleural bilateral, de leve cuantía, similar que en el estudio previo. Corazón aumentado de tamaño, con crecimiento de auricula izquierda, calcificaciones en el plano de la válvula mitral. Aorta torácica de calibre conservado. Vía venosa central izquierda, con extremo de catéter insinuado en la vena cava superior y otra vía derecha con extremo de catéter a nivel de la aurícula derecha. No hay derrame pericárdico.